Antecedentes clínicos: Neumotórax derecho, tabaquismo, dolor en hemitórax derecho. No se cuenta con exámenes previos.
Hallazgos: Vía aérea principal permeable. No se observa focos de condensación. Leve a moderado neumotórax derecho, asociado a mínima cantidad de líquido en el espacio pleural ipsilateral. Enfisema pulmonar paraseptal leve, mayor en el ápice derecho. No se observa nódulos sospechosos. Grandes vasos mediastínicos de calibre normal. Corazón de tamaño normal. No se observa adenopatías mediastínicas. Esqueleto torácico sin lesiones destructivas.
Impresión diagnóstica: Leve a moderado neumotórax derecho. Enfisema pulmonar leve.